Informe de TC de tórax

Descripción de hallazgos:
Examen técnicamente adecuado, con buena opacificación de la arteria pulmonar y sus ramas. No se observan defectos de llene en el árbol arterial pulmonar compatibles con trombos. Tronco de la arteria pulmonar de 24 mm de diámetro. Cámaras cardiacas de tamaño conservado, con relación VD/VI < 1. Corazón de tamaño normal Grandes vasos mediastínicos sin alteraciones. No se observan adenopatías mediastínicas No se identifica derrame pleural ni pericárdico Árbol traqueo-bronquial principal permeable. Enfisema paraseptal y centrolobulillar bilateral, de predominio en lóbulos superiores Nódulo pulmonar de forma irregular, que mide 9 mm, en el segmento apical del lóbulo superior derecho. Esqueleto torácico sin lesiones destructivas,

Impresión diagnóstica:
Examen sin evidencias de tromboembolismo pulmonar. Nódulo pulmonar de 9 mm en lóbulo superior derecho, indeterminado en este estudio. Se sugiere controlar. Enfisema pulmonar bilateral.